TC de tórax

Descripción de hallazgos:
Árbol traqueo-bronquial principal permeable, se observa engrosamiento de las paredes bronquiales. Leve dilatación bronquial cilíndrica en el lóbulo medio y en la língula. Sin imágenes de condensación ni nódulos sospechosos. En la base hemitórax derecho se observa un nódulo aspecto benigno, de 6 mm. Escasas imágenes de enfisema. Superficies pleurales normales, sin derrame. Corazón de tamaño normal. Aorta de trayecto y calibre normal con calcificaciones parietales en aorta ascendente, arco aórtico y aorta descendente. Arteria pulmonar, vena cava superior e inferior de trayecto y calibre normales. No se observan linfonodos mediastínicos ni hiliares aumentados de tamaño. Esqueleto torácico con cambios degenerativos, sin lesiones traumáticas ni infiltrativas evidentes.

Impresión:
Examen sin evidencia de diseminación intratorácica. Leve enfisema. Leve dilatación bronquial en el lóbulo medio y língula. Ateromatosis aórtica y coronaria.